Antecedentes clínicos: Neoplasia gástrica.
Descripción de hallazgos: Tráquea y bronquios permeables. Enfisema pulmonar de predominio paraseptal con bulas de hasta 5 cm en los lóbulos inferiores. Algunas opacidades irregulares en las regiones superiores, periféricas, de aspecto residual. Leve reticulado y aumento atenuación en vidrio esmerilado periférico de la base derecha, inespecífico. No se observan focos de condensación o nódulos sospechosos. En la región pleural derecha se observa una lesión lipomatosa de 33 x 13 mm homogénea. No se observa derrame pleural. Aorta torácica y arteria pulmonar de calibre conservado. Placas de ateroma en la pared aórtica y arterias coronarias. Corazón de tamaño normal. Linfonodos hiliares y mediastínicos sin alteraciones. No se observan adenopatías cervicales inferiores y/o axilares. Esófago levemente dilatado con contenido aéreo y líquido en su espesor. Grosor parietal conservado. Estructura ósea sin lesiones destructivas. Esclerosis en los extremos proximales de las clavículas
Impresión: No se observan hallazgos sugerentes de diseminación en el tórax. Leve dilatación esofágica. Reticulado y vidrio esmerilado periférico en la base derecha inespecífico. Enfisema pulmonar. Lesión lipomatosa subpleural derecha. Aterosclerosis aórtica y coronaria.